Informe de TC de tórax

Descripción de hallazgos:
Vía aérea principal permeable, con secreciones en el lumen de la tráquea. Oclusión por secreciones de los bronquios segmentarios del lóbulo inferior izquierdo. Foco de condensación y atelectasia de gran parte del lóbulo inferior izquierdo. Atelectasia segmentaria basal posterior derecha. Leve enfisema pulmonar centroacinar. Leve derrame pleural izquierdo y laminar derecho. Grandes vasos mediastínicos permeables. Catéteres yugulares bilaterales con extremos en el derecho en vena cava superior y el izquierdo en aurícula derecha. Corazón de tamaño normal. No se observa derrame pericárdico. Sonda enteral avanzada a abdomen. No se observa adenopatías ni lesiones óseas destructivas. Tiroides aumentada de tamaño, con nódulos hipodensos bilaterales, algunos parcialmente calcificados.

Impresión diagnóstica:
Condensación y atelectasia lobar inferior izquierda, con signos de obstrucción bronquial por secreciones. Leve derrame pleural izquierdo y laminar derecho. Leve enfisema pulmonar. Bocio nodular.